Informe de TC de tórax
Descripción de hallazgos: Arbol traqueobronquial principal permeable. Pulmones bien insuflados. No se observan focos de condensación ni nódulos. Se observa en el segmento apical derecho una pequeña banda de aspecto cicatricial post-quirúrgica. No se observan bulas. No se observa derrame pleural ni neumotórax. Grandes vasos mediastínicos de trayecto y calibre normal. No se observa linfonodos mediastínicos aumentados de tamaño. Corazón de tamaño normal. No se observa derrame pericárdico. Hígado disminuído difusamente de densidad.
Impresión diagnóstica: Cambios post-quirúrgicos apicales derechos.